Informe de TC de tórax
Hallazgos: Se obtiene constraste adecuado de la arteria pulmonar. Tronco de la arteria pulmonar dilatado (3,2 cm). Disminución abrupta del calibre de la arteria interlobar, con interrupción del paso de contraste hacia las ramas segmentarias basales del lobulo inferior. Las restantes ramas arteriales pulmonares no presentan alteraciones. Dilatación de arterias bronquiales. Dilatación de la aurícula derecha. Relación VD/VI menor a 1. Dispositivo marcapasos en pared abdominal, con 2 electrodos epicardicos en AD, uno en tracto de salida del VD y otro en pared inferior del VD. Pulmones sin alteraciones salvo algunas bandas atelectasicas o cicatriciales en el lobulo inferior derecho.